TC de tórax

Hallazgos:
Árbol traqueo-bronquial permeable, con engrosamiento parietal difuso e impactaciones mucosas de la vía aérea distal. Pulmones sin imágenes de condensación. Moderado enfisema paraseptal y centrolobulillar bilateral de predominio en lóbulos superiores y mayor a derecha, con bulas apicales. Numerosos nodulillos centrolobulillares bilaterales mal definidos de predominio en los lóbulos superiores y periféricos. Dos nódulos pulmonares sólidos en el segmento basal lateral del lóbulo inferior derecho de 6 mm (imagen 234). Opacidad nodular de 8 mm en el segmento basal anterior del lóbulo inferior derecho (imagen 215). Nódulo pulmonar sólido de 4 mm en el segmento posterior del lóbulo inferior izquierdo (imagen 256). Otros nódulos pulmonares sólidos bilaterales de hasta 3 mm. Superficies pleurales y pericardio sin alteraciones. Corazón de tamaño normal. Grandes vasos mediastínicos de trayecto normal. La aorta ascendente mide 40 mm. Escasas placas ateromatosas calcificadas marginales en la aorta descendente No se observa linfonodos mediastínicos aumentados de tamaño. Esqueleto torácico sin lesiones traumáticas ni infiltrativas evidentes.

Impresión:
Signos de bronquiolitis respiratoria, en relación con hábito tabáquico. Moderado enfisema pulmonar. Nódulos pulmonares bilaterales de aspecto indeterminado. Leve dilatación de aorta ascendente. Ateromatosis aórtica.